Tomografía computada de tórax
Hallazgos: Examen técnicamente suficiente, con adecuada opacificación de la arteria pulmonar y sus ramas. No se observa defectos de llene sugerentes de trombos. Tronco de la arteria pulmonar mide 24 mm. Cámaras cardíacas de tamaño conservado, con relación VD/VI < a 1. Grandes vasos mediastínicos de trayecto y calibre normales. Superficies pleurales y pericardio sin alteraciones. Adenopatías paraaórtica, paratraqueal superior derecha, subcarinales e hiliares derechas de hasta 14 mm, sin cambios significativos. Vía aérea central permeable. Mayor extensión de las opacidades parcheadas en vidrio esmerilado comprometiendo actualmente todos los segmentos pulmonares, con persistencia de las condensaciones de distribución predominantemente periférica. No se observa lesiones óseas destructivas. Cambios degenerativos de la columna cervical baja y dorsal media. IMRPESIÓN: Examen sin evidencia de tromboembolismo pulmonar. Progresión del compromiso parenquimatoso pulmonar, con moderada mayor extensión de las opacidades en vidrio esmerilado y persistencia de las condensaciones. Resto sin cambios significativos.